INFORME DE TC DE TÓRAX
HALLAZGOS: Examen técnicamente adecuado, con buena opacificación de la arteria pulmonar y sus ramas. No se observan defectos de llene en el árbol arterial pulmonar compatibles con trombos. Cámaras cardiacas de tamaño normal, con relación VD/VI < 1. Grandes vasos mediastínicos sin alteraciones. Masa neoplásica en el segmento posterior del LSD, de discreto menor tamaño que en examen anterior, actualmente mide 31 x 31 mm. Engrosamiento intersticial nodular periférico y axial de similar extensión respecto a examen anterior. No hay focos de condensación. Densidades reticulares periféricas posiblementes dadas por hipoventilación. Enfisema pulmonar sin cambios. No se observa derrame pleural ni neumotórax. Superficie pericárdica sin alteraciones.. Adenopatías prevasculares y en el mediastino anterior, de menor tamaño. Adenopatías paratraqueales derechas de menor tamaño, las inferiores actualmente miden 22 mm, persistiendo la compresión de la carina y el bronquio fuente derecho pero con menor estenosis del lumen. Adenopatías subcarinales e hiliares derechas no presentan cambios significativos en su tamaño. Adenopatías supraclaviculares derechas de similar tamaño. Esqueleto torácico sin lesiones traumáticas ni infiltrativas evidentes. Catéter de QMT con lumen distal en la vena innominada.
IMPRESIÓN: Examen sin evidencias de tromboembolismo pulmonar. Masa neoplásica en el LSD de discreto menor tamaño respecto a estudio previo, y signos de linfangitis carcinomatosa sin cambios. Adenopatías mediastínicas de leve menor tamaño y con menor compresión sobre la traquea y el bronquio fuente derecho. Adenopatías hiliares derechas, subcarinales y supraclaviculares sin variaciones significativas. .